Tomografía computada de tórax

Hallazgos:
Contenido hipodenso en bronquios para los segmentos basales posteriores de ambos lóbulos inferiores. Tráquea y resto de bronquios principales permeables. Pequeños traqueoceles posteriores derechos sin cambios. No se observan focos de condensación en el parénquima pulmonar. Persiste leve disminución de volumen del lóbulo superior derecho, con algunas bronquiectasias por tracción y bandas parenquimatosas de aspecto cicatricial en el segmento posterior del lóbulo superior derecho, sin cambios. No se identifican nódulos pulmonares sospechosos. Pleura y pericardio sin alteraciones. Corazón de tamaño normal. Mediastino con clips metálicos en situación paratraqueal derecha. Grandes vasos mediastínicos de calibre y trayecto normales. No se observan linfonodos mediastínicos e hiliares mayores a 10 mm. Sin lesiones óseas destructivas.

Impresión diagnóstica:
Examen sin evidencias de diseminación intratorácica. Cambios post quirúrgicos de lóbulo superior derecho.